Informe de TC de tórax

Hallazgos:
Nódulos pulmonares estables al comparar con estudio previo. El nódulo de mayor tamaño se ubica en el lóbulo medio y mide 9 mm. No se observa otros nódulos ni focos de condensación. Superficies pleurales normales. Grandes vasos y corazón sin cambios. Linfonodos mediastínicos normales.

Impresión diagnóstica:
Nódulos pulmonares estables al comparar con estudio previo. Comparar con estudio previo.